Tomografía computada de tórax
Hallazgos: Examen limitado por artefacto de movimiento respiratorio. Vía aérea principal permeable, con abundantes secreciones en el lumen de la tráquea y bronquio lobar inferior derecho. Focos de condensación de predominio peribroncovascular en los lóbulos inferiores, mayor a derecha y, en menor medida, en el lóbulo medio. No se observa derrame pleural. Grandes vasos mediastínicos permeables. Aumento de calibre del tronco de la arteria pulmonar, mide 30 mm. Corazón con leve aumento de tamaño la aurícula izquierda. No se observa derrame pericárdico. Calcificaciones en arterias coronarias. No se identifica adenopatías. Lesión nodular ovalada bien delimitada con densidad de tejido adiposo subescapular derecha, de aproximadamente 41 mm, sin alteraciones del tejido circundante. Esqueleto torácico sin lesiones infiltrativas. Discreta disminución de altura de octavo cuerpo vertebral dorsal. Secuelas traumáticas costales anteriores derechas.
Impresión diagnóstica: Focos de condensación bibasales, con signos de obstrucción bronquial por secreciones del bronquio lobar inferior derecho, posiblemente secundarios a aspiración. Cardiomegalia leve. Leve dilatación del tronco de la arteria pulmonar. Ateromatosis coronaria. Lesión de estirpe lipomatosa subescapular derecha, posiblemente lipoma.